Informe de TC de tórax

Hallazgos:
Tráquea y árbol bronquial principal permeable. No se observa focos de condensación ni nódulos sospechosos. No se observa el derrame pleural ni neumotórax. Banda atelectásica en el lóbulo superior derecho. Cisura accesoria en el lóbulo inferior izquierdo. Corazón de tamaño normal. No se observa derrame pericárdico. Calcificaciones coronarias. Grandes vasos mediastínicos de calibre y trayecto conservado. El tronco de la arteria pulmonar mide 24 mm. Ateromatosis calcificada del arco aórtico, vasos supraaórticos y aorta descendente. Leve dilatación esofágica. No se observa linfonodos mediastínicos aumentados de tamaño. Foco de enostosis en el cuerpo vertebral T11. Leve espondilosis dorsal. No se observa lesiones óseas destructivas. Acuñamiento de cuerpo vertebral cervical bajo, con leve mal alineamiento del muro posterior vertebral. Costilla cervical derecha, como variante anatómica.

Impresión:
Ateromatosis aortocoronaria. Dilatación esofágica.